Descripción de hallazgos:
Traquea y bronquios principales permeables. Condensación en el lóbulo inferior izquierdo que compromete los segmentos basales con respeto del segmento superior. Derrame pleural bilateral mayor a izquierda, no loculado. Bandas atelectásicas basales bilaterales. El nódulo visualizado en radiografía corresponde a un nódulo ubicado en el lóbulo superior derecho de 1,2 x 1,4 cm., con broncograma aéreo en su interior y distorsión de estructuras bronquiales. Sus contornos son espiculados y algunos de ellos contactan la superficie pleural. Su aspecto es sospechoso de una lesión neoplásica. Aorta elongada. Arteria pulmonar normal. Corazón de tamaño normal. No se observan linfonodos hiliares o mediastínicos aumentados de tamaño. Adyacente a la vena yugular y origen de la vena cava superior se observa leve a moderada cantidad de líquido de alta densidad y gas que impresiona ser secundario a una punción previa.

Impresión:
Condensación en el lóbulo inferior izquierdo. Derrame pleural bilateral mayor a izquierda. Nódulo pulmonar del lóbulo superior derecho sospechoso de una lesión neoplásica. En el diagnóstico diferencial podría mencionarse una fibrosis focal. Se sugiere considerar evaluación con PET CT.